TOMOGRAFÍA COMPUTADA DE TÓRAX

HALLAZGOS:
Arbol traquebronquial principal permeable. Importante ascenso de la cúpula frénica derecha. Foco de condensación y banda atelectásica en el lóbulo medio y segmentos basales del lóbulo inferior derecho, . Derrame pleural derecho de escasa cuantía. Escasas imágenes de enfisema paraseptal en ambos lóbulos superiores. También se observan algunas imágenes aisladas de enfisema centrolobulillar en el lóbulo superior derecho. El árbol traqueobronquial principal se observa permeable. No se observan linfonodos mediastínicos aumentados de tamaño. Estructuras vasculares mediastínicas sin alteraciones. Cámaras cardiacas de tamaño normal.